Hallazgos: Árbol traqueo-bronquial principal permeable. Leve engrosamiento de la pared bronquial de la región hiliar. Leve engrosamiento pleuro-parenquimatoso apical bilateral, de aspecto inespecífico. No se identifica focos de condensación. Cuatro pequeños nódulos pulmonares en el LSD, el de mayor tamaño de 7 mm en el segmento posterior del LSD (imagen 147). Granulomas calcificados bilaterales. Enfisema centrolobulillar y paraseptal, de predominio en los lóbulos superiores. Superficies pleurales y pericardio sin alteraciones. Corazón de tamaño normal. Calcificaciones en las arterias coronarias. Dilatación de aorta ascendente, mide 42 mm en la región tubular. Placas de ateroma en la pared aórtica y arterias coronarias. Arteria pulmonar de calibre conservado. No se observan adenopatías hiliares o mediastínicas. Esqueleto torácico sin lesiones traumáticas ni infiltrativas evidentes. Leve aumento de tamaño de la glándula tiroides con pequeños nódulos tiroídeos. Nefrolitiasis izquierda no obstructiva. Pequeño aneurisma esplénico calcificado.
Impresión: Pequeños nódulos pulmonares inespecíficos. Moderado enfisema pulmonar. Ateromatosis aortocoronaria. Dilatación leve de aorta ascendente. Bocio multinodular.